Informe de TC de tórax

Hallazgos:
Examen limitado por adquisición en espiración y por artefacto de movimiento respiratorio Tráquea y bronquios principales permeables. Opacidades en vidrio esmerilado pulmonares bilaterales en las regiones posteriores, que impresionan dadas por hipoinsuflación. No se observan imágenes de condensación. No se identifica neumotórax. No se observa derrame pleural. Corazón aumentado de tamaño, con crecimiento de cámaras derechas. Calcificaciones en arterias coronarias. Grandes vasos mediastínicos de calibre normal. Linfonodos mediastínicos de tamaño normal. Linfonodo axilar derecho de 13 mm. Fracturas mínimamente desplazadas de aspecto reciente de los arcos costales anteriores 6to al 10mo. Fracturas costales anteriores bilaterales consolidadas.

Impresión:
Fracturas costales izquierdas de aspecto reciente. Cardiomegalia. Arteromatosis cálcica de las arterias coronarias.